Hallazgos:
Examen técnicamente adecuado, con buena opacificación de la arteria pulmonar y sus ramas. Defecto de llene central en la arteria del segmento lingular. Defecto de llene periférico en la arteria para el segmento basal posterior y en el origen de la arteria para el segmento basal lateral del lóbulo inferior derecho. Tronco de la arteria pulmonar de 24 mm de diámetro. Cámaras cardiacas de tamaño conservado, con relación VD/VI < 1. Grandes vasos mediastínicos sin alteraciones. Leve ateromatosis aórtica. No se observan linfonodos mediastínicos aumentados de tamaño. Superficies pleurales y pericardio sin alteraciones. Árbol traqueo-bronquial principal permeable. Pequeño bandas atelectásicas bibasales. No se identifican nódulos mayores de 6 mm. Esqueleto torácico sin lesiones traumáticas ni infiltrativas evidentes. Quiste hepático en el segmento IV.

Impresión:
Signos de tromboembolismo pulmonar agudo de la arteria para el segmento lingular, sin evidencia sobrecarga cardíaca. Signos de tromboembolismo pulmonar crónico en las arterias para los segmentos basal posterior y basal lateral del lóbulo inferior derecho. Leve ateromatosis aórtica. Bandas atelectásicas bibasales. Quiste hepático.